Tomografía computada de tórax

Descripción de hallazgos:
Árbol traqueo bronquial principal permeable. No se observa focos de condensación. El nódulo sólido del segmento superior del lóbulo inferior izquierdo, ha aumentado levemente de tamaño, ahora mide 10 mm (previamente 9 mm). Pequeño nódulo de 2 mm en el segmento basal posterior del lóbulo inferior derecho (imagen 92), sin cambios. No se observa nuevos nódulos. Superficies pleurales y pericardio sin alteraciones. Corazón de tamaño normal. Grandes vasos mediastínicos de calibre y configuración habitual. No se observan linfonodos hiliares ni mediastínicos mayores a 10 mm. Esqueleto torácico sin lesiones infiltrativas. Cambios degenerativos de columna dorsal. Reservorio subcutáneo pectoral derecho, con catéter con extremo distal en aurícula derecha.

Impresión:
Nódulo pulmonar izquierdo de mayor tamaño que en estudios previos.